Informe de TC de tórax
Descripción de hallazgos: Árbol traqueo-bronquial principal permeable, con secreciones en el lumen de la tráquea. Tubo traqueal a 39 cm sobre la carina. Foco de condensación en el LII con extensión hacia el segmento lingular inferior, de mayor tamaño que en examen previo. Pequeño foco de relleno alveolar en el segmento apicoposterior de lóbulo superior izquierdo. En el LID, en la región central del lóbulo medio y en el segmento posterior del lóbulo superior derecho han aparecido opacidades nodulares y de relleno alveolar de predominio subpleural, algunas confluentes, de hasta 14 mm de diámetro, con áreas de vidrio esmerilado intra-lobulillar y leve engrosamiento septal liso basal. Leve derrame pleural izquierdo y moderado a derecha. Leve derrame pericárdico. Corazón de tamaño normal. Grandes vasos mediastínicos de trayecto y calibre normales. No se observa linfonodos mediastínicos aumentados de tamaño. Esqueleto torácico sin lesiones infiltrativas. Catéter venoso yugular derecho con extremo distal en la aurícula derecha. Sonda enteral con extremo distal bajo el diafragma.
Impresión: Foco de condensación en el LII y opacidades nodulares y de relleno alveolar en el pulmón derecho y LSI, compatibles con un proceso infeccioso. Derrame pleural bilateral mayor a derecha. Leve derrame pericárdico.